Descripción de hallazgos:
Árbol traqueobronquial principal permeable. No se han agregado focos de condensación. Ha aparecido engrosamiento septal liso y engrosamiento del intersticio axial en ambas bases pulmonares. Ha disminuido significativamente el derrame pleural izquierdo, actualmente es laminar y se observa mejor expansión del LII, con pigtail de drenaje pleural en la base pulmonar izquierda. Persisten bandas atelectásicas basales ipsilaterales. Ha aparecido derrame pleural laminar derecho y algunas bandas atelectásicas subsegmentarias basales. Aorta de calibre normal. El tronco de la arteria pulmonar dilatado, mide 35 mm. Opacificación obtenida a nivel de la arteria pulmonar subóptima para evaluación de tromboembolismo, no logrando identificar en este contexto defectos de llene categóricos del árbol arterial compatibles con trombos. Corazón de tamaño normal. Calcificaciones valvulares aórticas y del anillo mitral. Derrame y realce pericárdico, sin cambios significativos. Adenopatías paratraqueales derechas e hiliares sin variación. Catéter venoso central yugular derecho con extremo distal insinuado en la aurícula derecha.

Impresión:
Derrame pleural bilateral laminar. Se han agregado algunos signos de congestión pulmonar. Derrame y signos de pericarditis, sin cambios. Resto sin variación significativa.